HALLAZGOS: Examen técnicamente adecuado, con buena opacificación de la arteria pulmonar y sus ramas. No se observan defectos de llene en el árbol arterial pulmonar compatibles con trombos. Tronco de la arteria pulmonar de 22 mm de diámetro. Cámaras cardiacas de tamaño conservado, con relación VD/VI < 1. Grandes vasos mediastínicos sin alteraciones. No se observan linfonodos mediastínicos aumentados de tamaño. Superficies pleurales y pericardio sin alteraciones. Árbol traqueo-bronquial principal permeable. Pulmones adecuadamente insuflados, sin imágenes de condensación ni nódulos. Atelectasias subsegmentarias en ambos lóbulos inferiores. Esqueleto torácico sin lesiones. Leve neumoperitoneo.
IMPRESIÓN: Examen sin evidencias de tromboembolismo pulmonar. Atelectasias subsegmentarias en ambos lóbulos inferiores. Leve neumoperitoneo.